Informe de TC de tórax

Hallazgos:
Examen técnicamente adecuado, con buena opacificación de la arteria pulmonar y sus ramas. No se observan defectos de llene en el árbol arterial pulmonar compatibles con trombos. Tronco de la arteria pulmonar aumentado de calibre, mide 32 mm de diámetro. Corazón de tamaño aumentado, principalmente a expensas de las cámaras cardíacas derechas, con hipertrofia de la pared ventricular derecha, mide hasta 5 mm. Ateromatosis de arterias coronarias. Aorta torácica de calibre conservado con placas calcificadas marginales. Dilatación de las arterias bronquiales de hasta 3 mm. No se observan linfonodos mediastínicos aumentados de tamaño. Superficies pleurales y pericardio sin alteraciones. Árbol traqueo-bronquial principal permeable. Patrón en mosaico de perfusión bilateral y de predominio hacia las bases. Persiste fino reticulado subpleural de predominio en la base izquierda donde hay algunas bronquiolectasias por tracción, sin cambios significativos con respecto estudio previo. Nódulos centrolobulillares en vidrio esmerilado bilaterales de predominio en lóbulos superiores, posiblemente en contexto de hipertensión pulmonar primaria. No se identifican imágenes de condensación. Esqueleto torácico sin lesiones. Hígado de contorno nodular con prominencia del lóbulo caudado. Esplenomegalia.

Impresión:
Examen sin evidencias de tromboembolismo pulmonar. Signos de hipertensión pulmonar severa asociada a cardiomegalia a expensas de las cámaras cardíacas derechas con hipertrofia ventricular derecha. Leves cambios fibrosos basales, sin cambios significativos. Daño hepático crónico con signos de hipertensión portal. Ateromatosis aórtica y de arterias coronarias.